Tomografía computada de tórax
Descripción de hallazgos: Vía aérea principal permeable. Leve dilatación bronquiolar en el lóbulo inferior derecho. Signos de lobectomía inferior izquierda. No se observa focos de condensación. Nódulo sólido de 7 mm en el segmento lingular (imagen 184) y dos nódulos sólido parcialmente calcificado de 5 mm en el segmento posterior del lóbulo superior derecho (imagen 137) y en el segmento medial de la língula (imagen 211), sin cambios. Otros nódulos bilaterales menores de 5 mm también se mantienen estables. Mínimo enfisema centrolobulillar, de similar extensión. Líquido pleural laminar residual izquierdo de similar cuantía. Grandes vasos mediastínicos permeables y de calibre conservado. Placas de ateroma parcialmente calcificadas en la aorta descendente. Corazón de tamaño normal. No se observa derrame pericárdico. Algunos linfonodos mediastínicos, no mayores de 10 mm. Pequeña hernia hiatal por deslizamiento. Esqueleto torácico sin lesiones destructivas.
Impresión diagnóstica: Nódulos pulmonares bilaterales, estables. Resto del estudio sin cambios significativos.